TOMOGRAFÍA COMPUTADA DE TÓRAX
DESCRIPCIÓN DE HALLAZGOS: Árbol traqueo-bronquial principal permeable. Engrosamiento difuso de las paredes bronquiales. Cisura accesoria medial del lóbulo inferior derecho. No se observan imágenes de condensación ni nódulos sospechosos. Leve enfisema paraseptal. Superficies pleurales y pericardio sin alteraciones. Leve dilatación del VI. Grandes vasos mediastínicos de trayecto y calibre normales. El tronco de arteria pulmonar mide 22 mm. No se observan linfonodos mediastínicos aumentados de tamaño. Escaso tejido tímico de características conservadas. No se observan lesiones óseas de aspecto agresivo.
IMPRESIÓN DIAGNÓSTICA: Leve enfisema pulmonar. Leve dilatación del VI.